HALLAZGOS: Árbol traqueo bronquial principal permeable. Leve enfisema parseptal apical bilateral. Cambios post-quirúrgicos y suturas metálicas en el lóbulo superior derecho, con resección parcial del segmento apical, y sutura basal lateral inferior derecha. No se observan imágenes de condensación. Nódulo de 6 mm adyacente a la superficie mediastínica en el lóbulo superior derecho (imagen 137). No se observa neumotórax ni derrame pleural. Vasos supra-aórticos de calibre y trayecto conservados. Arco aórtico con placas calcificadas marginales. El tronco de la arteria pulmonar mide 29mm de diámetro transverso. Corazón de tamaño normal. Adelgazamiento de la pared del septo interventricular. No es posible descartar una comunicación a este nivel. Calcificaciones de la coronaria descendente anterior. Aparentemente existe un stent a este nivel. No se observa derrame pericárdico. Sonda marcapaso epipericárdico que se extiende desde la región anterior del ventrículo derecho hasta el peritoneo, en epigastrio. Alambres de esternotomía continuos. Reservorio de quimioterapia pectoral anterior derecho, asociado a enfisema de las partes blandas del hemitórax superior derecho.
IMPRESIÓN: Enfisema de las partes blandas de la región ánterosuperior del hemitórax derecho, en relación a reservorio de quimioterapia. Cambios post-quirúrgicos hemicampo pulmonar derecho. Nódulo pulmonar derecho de naturaleza indeterminada. Aterosclerosis coronaria. Ateromatosis aórtica.